Hallazgos:
Examen técnicamente adecuado, con buena opacificación de la arteria pulmonar y sus ramas. No se observan defectos de llene en el árbol arterial pulmonar compatibles con trombos. Tronco de la arteria pulmonar aumentado de calibre, mide 35 mm de diámetro. Cardiomegalia a expensas de cavidades izquierdas, con marcada dilatación ventricular izquierda. Relación VD/VI < 1. Grandes vasos mediastínicos sin alteraciones. No se observan linfonodos mediastínicos aumentados de tamaño. Derrame pleural bilateral, leva a moderado a derecha y leve a izquierda. Pericardio sin alteraciones. Árbol traqueo-bronquial principal permeable. Focos de condensación y áreas de relleno alveolar con broncograma aéreo en ambos segmentos anteriores de los lóbulos superiores, mayor a izquierda, además se observan áreas de relleno alveolar y vidrio esmerilado en el resto de los segmentos pulmonares con mayor compromiso hacia las bases. Leve engrosamiento del intersticio periférico hacia las bases. Cambios postquirúrgicos de columna dorsal con material de osteosíntesis con extensas barras con fijaciones a las láminas vertebrales.

Impresión diagnóstica:
Examen sin evidencias de tromboembolismo pulmonar. Aumento de calibre de arteria pulmonar. Cardiomegalia a expensas de cavidades izquierdas. Focos de condensación y relleno alveolar multisegmentarios, con mayor compromiso en ambos segmentos anteriores de los lóbulos superiores, de probable etiología inflamatoria-infecciosa o congestivo. Se sugiere controlar. Derrame pleural bilateral, leva a moderado a derecha y leve a izquierda. Cambios postquirúrgicos de columna dorsal.